Informe de TC de tórax
Hallazgos: Árbol traqueobronquial principal de calibre conservado y permeable. No se identifican imágenes de condensación. En el espacio prevascular se identifica remanente timico No hay signos de derrame pleural ni de neumotórax. Aorta torácica, tronco de la arteria pulmonar y troncos arteriales supraaórticos de calibre normal. Corazón de tamaño normal, sin derrame pericárdico. No se observan linfoadenopatías mediastínicas.
Impresión: Examen sin hallazgos de significado patológico.